TOMOGRAFÍA COMPUTADA DE TÓRAX
HALLAZGOS: Tráquea y bronquios principales permeables. Leve derrame pleural bilateral, de mayor cuantía a izquierda. Atelectasias casi completas de los lóbulos inferiores y el segmento lingular inferior con algunas imágenes de impactación mucosa bronquial distal. No se observa derrame pericárdico. Corazón de tamaño normal. En este estudio no angiográfico, no se observan defectos de llene en las ramas pulmonares centrales. Persiste dilatación del tronco de la arteria pulmonar, hasta 35 mm de diámetro. Ateromatosis aórtica parcialmente calcificada. Catéter venoso con extremo en la confluencia innominada - cava superior. No se identifican linfonodos mediastínicos aumentados de tamaño. Cambios degenerativos de la columna dorsal. Nódulo tiroideo derecho.
IMPRESIÓN DIAGNÓSTICA: Leve derrame pleural bilateral, mayor a izquierda, atelectasias de lóbulos inferiores y língula. Signos de hipertensión pulmonar. Ateromatosis aórtica.